TC de tórax
Hallazgos: No se observan defectos de llene en el árbol arterial pulmonar compatibles con trombos. Tronco de la arteria pulmonar de calibre levemente aumentado, midiendo hasta 30 mm de diámetro. Corazón de tamaño en el límite normal, con relación VD/VI < 1. Aorta de calibre normal. No se observan linfonodos mediastínicos aumentados de tamaño. Superficies pleurales y pericardio sin alteraciones. Árbol traqueo-bronquial principal permeable, con una traqueostomía, bien posicionado. Pulmones sin imágenes de condensación, con pequeñas bandas atelectásicas subsegmentarias bibasales y escasas opacidades reticulares en la periferia del segmento basal posterior derecho, asociadas a algunas imágenes quísticas de aspecto enfisematoso de hasta 15mm. En el segmento lateral del lóbulo medio se identifica un pequeño nódulo sólido de 4mm. (imagen 143) Esqueleto torácico sin lesiones de aspecto agresivo.
Impresión diagnóstica: No se identifican signos de tromboembolismo pulmonar. Arteria pulmonar de calibre límite superior. Enfisema aislado en el LID.